TC DE TÓRAX
HALLAZGOS: Árbol tráqueo-bronquial principal permeable. Enfermedad pulmonar difusa, caracterizada por presencia de retículo, extensas bronquiectasias y bronquioloectasias por tracción, de predominio periférico y con gradiente ápico-basal. No se observa panalización como rasgo predominante. No se observa imágenes de condensación. No hay nódulos de aspecto sospechoso. Corazón de tamaño normal, con dilatación de cámaras derechas. Dilatación del tronco de la arteria pulmonar, mide 32 mm. Restantes vasos mediastínicos de calibre normal. Ateromatosis calcificada de aorta y tronco supraaórticos. Adenopatías paratraqueales, prevasculares, subaórticas e hiliares derechas, de hasta 18 mm de diámetro menor. No se observa lesiones óseas destructivas. Quistes hepáticos de hasta 17 mm. Pequeña hernia hiatal por deslizamiento.
IMPRESIÓN: Enfermedad pulmonar difusa, con extensa fibrosis, con patrón de posible UIP, pudiera corresponder a UIP o NSIP fibrosa. Adenopatías mediastínicas. Signos de hipertensión pulmonar. Ateromatosis aórtica y de troncos supraaórticos.